Hallazgos:
Vía aérea principal permeable. No se observa focos de condensación. Pequeño nódulo subsólido apical derecho (imagen 90) de 5 mm y pequeños nódulos sólidos del segmento lateral del lóbulo medio y basal posterior del lóbulo inferior izquierdo (imágenes 238 y 285), sin cambios. Tampoco presenta variaciones la opacidad focal predominantemente quística del segmento superior del lóbulo inferior izquierdo de 13 mm (imagen 195). No han aparecido otros nódulos. Superficie pleural lisa, no se observa derrame. Grandes vasos mediastínicos de calibre normal. Corazón de tamaño normal. Calcificaciones en arterias coronarias. No se identifica adenopatías mediastínicas o hiliares. Lesión de densidad de tejido adiposo en el espesor del plano muscular de la pared torácica lateral derecha, de 9,7 cm, bien delimitada, con finos tabiques en su interior, sin cambios significativos. No se observa lesiones óseas destructivas. Disminución difusa de la densidad hepática.

Impresión diagnóstica:
Nódulos pulmonares derechos y opacidad nodular quística del lóbulo inferior izquierdo, estables. Ateromatosis coronaria. Lesión de estirpe lipomatosa intramuscular en pared torácica derecha. Esteatosis hepática difusa.